Tomografía computada de tórax
Descripción de hallazgos: Vía aérea central principal permeable. No identifico imágenes de condensación ni nódulos pulmonares sospechosos. Opacidades posteriores y banda basal izquierda de aspecto atelectásico. Grandes vasos mediastínicos de calibre conservado. Arteria subclavia derecha aberrante, como variante anatómica. Corazón de tamaño normal. Superficies pleurales y pericardio sin alteraciones. No se observan adenopatías en mediastino. Tejido de densidad de partes blandas en mediastino anterior, que puede corresponder a tejido tímico. Esqueleto torácico sin lesiones de aspecto agresivo. Barras y tornillos de estabilización en columna tóraco-lumbar.
Impresión diagnóstica: Estudio sin evidencia de diseminación primario conocido.